TC de tórax
Hallazgos: Vía aérea principal permeable. No se observa focos de condensación Nódulo pulmonar sólido de 4 mm en el segmento posterior del lóbulo superior derecho (imagen 80), sin cambios respecto a estudio previo. Superficies pleurales y pericardio sin alteraciones. Corazón de tamaño normal. Placas de ateroma parcialmente calcificadas en aorta y coronarias. Grandes vasos mediastínicos de trayecto y calibre conservados. No se observa linfonodos mediastínicos aumentados de tamaño. Linfonodos prominentes hiliares derechos, sin cambios. Esqueleto torácico sin lesiones traumáticas o infiltrativas evidentes. Aumento de tamaño del lóbulo tiroideo derecho. Reservorio de quimioterapia sobre el pectoral mayor derecho con extremo distal del catéter en vena cava superior.
Impresión: Pequeño nódulo pulmonar derecho inespecífico, sin cambios. Resto del estudio sin nuevos hallazgos de relevancia.